HALLAZGOS:
Árbol tráqueo-bronquial principal permeable. Grandes vasos mediastínicos de trayecto y calibre normal. Pulmones bien insuflados, sin sombras de condensación. Nódulo de 3 mm en relaciona la cisura menor Nódulo de 4.2 mm en el segmento anterior del lóbulo inferior derecho. Nódulo de 2 mm en el segmento lateral del lóbulo inferior derecho. Nódulo de 3 mm paracisural izquierdo Nódulo de 3 mm en el segmento apicoposterior del lóbulo superior izquierdo Nódulo de 1 mm en el segmento anterior del lóbulo superior izquierdo Nódulo de 2 mm en el segmento posterior del lóbulo inferior izquierdo Banda atelectasica basal izquierda. No se observa derrame pleural. No se observa linfonodos mediastínicos aumentados de tamaño. Corazón de tamaño normal.

IMPRESIÓN DIAGNÓSTICA:
Nódulos pulmonares de naturaleza indeterminada, se sugiere control con TAC en 6 o 12 meses.